HALLAZGOS: Tubo traqueal bien situado. Persisten la atelectasia y condensación que predominan en los segmentos basal posterior y basal lateral de los lóbulos inferiores. A izquierda es mayor que en el estudio previo y a derecha muy similar. Derrame pleural laminar en el lado izquierdo. En el resto del parénquima se observa tenue vidrio esmerilado en el lóbulo superior izquierdo, donde previamente había una condensación. Corazón sin cambios. No se observan adenopatías mediastínicas o hiliares. Catéter venoso yugular derecho en vena cava superior. Estructura ósea sin lesiones.
IMPRESIÓN: Condensación y atelectasia en ambos lóbulos inferiores.